Informe de TC de tórax

Hallazgos:
Arbol tráqueo bronquial principal permeable. Estructuras vasculares mediastínicas sin alteraciones. No se observan linfonodos mediastínicos aumentados de tamaño. No se observa nódulos pulmonares. Cámaras cardíacas de tamaño normal.

Impresión:
Examen sin signos de diseminación de su enfermedad de base.